Tomografía computada de tórax

Hallazgos:
Tráquea y bronquios principales permeables. En el parénquima pulmonar no observo signos de enfermedad intersticial, persiste una banda atelectásica retráctil en el segmento basal lateral del lóbulo inferior derecho sin variación. No hay áreas de condensación. No observo derrame pleural ni pericárdico. La aorta y la arteria pulmonar son de calibre normal, no observo defectos de llene en las ramas centrales de la arteria pulmonar. Corazón de tamaño normal. En los cortes que incluyen abdomen, muestran disminución del espesor de las cortezas renales.

Impresión:
Control de lupus, pequeña banda atelectásica basal derecha estable, no han aparecido nuevas lesiones intratorácicas.